Informe de TC de tórax
Hallazgos: Árbol traqueo-bronquial principal permeable. Foco de condensación periférico en el lóbulo superior derecho, de límites poco definidos, con tenues áreas de vidrio esmerilado periférico y cavitación central de 20 mm, presenta calcificaciones puntiformes en su espesor. Otros pequeños foco de relleno alveolar peribroncovascular en el segmento posterior del lóbulo superior derecho y en la periferia de la língula. Áreas de retículo subpleural con algunas bronquielectasias por tracción y vidrio esmerilado, mayor en base derecha y língula. No se observa panal. Leve enfisema paraseptal. Atelectasia del lóbulo inferior izquierdo, con signos de ocupación bronquios segmentarios por secreciones. Leve derrame pleural izquierdo. Corazón de tamaño normal. Grandes vasos mediastínicos de calibre y trayecto normales. Ateromatosis cálcica aórtica, de vasos supraórticos y coronarios. No se observa adenopatías mediastínicas, varios ganglios mediastínicos están calcificados. Esqueleto torácico sin lesiones traumáticas ni infiltrativas evidentes.
Impresión: Condensación del LSD cavitada, que puede ser de origen infeccioso o neoplásico. Enfisema y signos de enfermedad pulmonar difusa, con elementos de fibrosis. Atelectasia del lóbulo inferior izquierdo, con signos de ocupación bronquial. Leve derrame pleural izquierdo. Ateromatosis aórtica y coronaria.